Informe de TC de tórax

Hallazgos:
Examen limitado por artefacto de movimiento respiratorio. Arbol traqueobronquial principal permeable. Se aprecia distorsión y estenosis de lúmenes bronquiales correspondientes al segmento superior del lóbulo inferior derecho y segmento medial del lóbulo medio. En el segmento anterior del lóbulo superior derecho, se observa marcada disminución de la densidad del parénquima pulmonar, con escasas estructuras vasculares, este segmento se observa hiperinsuflado y en su interior se identifica una estructura tubular hipodensa con una calcificación excéntrica que impresiona corresponder a un broncocele. Atelectasias de aspecto pasivo, con bronquios permeables en lóbulo inferior izquierdo, en relación a escasa insuflación pulmonar y presencia de leve derrame pleural izquierdo. También hay leve derrame pleural a derecha sin realce de las hojas pleurales. Dos nódulos calcificados en el lóbulo medio, segmento lateral, de 6 mm cada uno. En el mediastino, se observan numerosos linfonodos de diámetro inferior a los 10 mm, en ubicación paratraqueal inferior y ventana aortopulmonar. Aorta marcadamente elongada, tortuosa y con calcificaciones parietales, presenta una dilatación leve de la porción descendente, que alcanza 4 cm y múltiples placas ateromatosas en superficie irregular, parcialmente calcificadas y que predominan en la aorta descendente. El corazón está moderadamente aumentado de tamaño en forma global. Derrame pericárdico laminar. El esófago torácico, presenta una sonda en su interior, la cual tiene su extremo distal dirigido hacia el abdomen. La arteria pulmonar es de calibre normal, permeable.

Impresión diagnóstica:
Los hallazgos descritos a nivel del lóbulo superior derecho, impresionan corresponder a un broncocele con hiperinsuflación secundaria. Alteración difusa de la vía aérea. Atelectasia de aspecto pasiva del lóbulo inferior izquierdo. Leve derrame pleural bilateral mayor a izquierda. Marcada ateromatosis y elongación de la aorta torácica. Cardiomegalia.